Tomografía computada de tórax

Descripción de hallazgos:
Examen con buena opacificación de la arteria pulmonar y sus ramas. Examen con artefactos de movimiento que disminuye la sensibilidad del examen. Defecto de llene central segmentario y subsegmentario de la arteria para segmento anterior del lóbulo superior izquierdo, compatibles con trombo. Tronco de la arteria pulmonar de 23 mm de diámetro. Cámaras cardiacas de tamaño conservado, con relación VD/VI < 1. Grandes vasos mediastínicos sin alteraciones. No se observan adenopatías mediastínicas. Leve derrame pleural derecho. No se observa derrame pericárdico. Árbol traqueo-bronquial principal permeable. Engrosamiento bronquial bilateral segmentario, en los lóbulos inferiores. Atelectasia parcial del lóbulo inferior derecho. No se identifican nódulos pulmonares menores a 5 mm Ateromatosis aórtica toráxica y abdominal y en el origen de los troncos supraórticos Esqueleto torácico sin lesiones traumáticas ni infiltrativas evidentes. Moderada ascitis asociado a engrosamiento nodular del peritoneo, descrito en tomografía dirigida contemporánea.

Impresión diagnóstica:
Tromboembolismo pulmonar agudo segmentario superior izquierdo, sin sobrecarga ventricular derecha. Leve derrame pleural derecho. Ateromatosis aórtica y troncos supraaórticos.